Tomografía computada de tórax

Hallazgos:
Arbol tráqueo bronquial principal permeable. Foco de condensación en segmentos basales del lóbulo inferior derecho. No se observa imágenes de enfisema. Derrame pleural derecho laminar. Grandes vasos mediastínicos sin alteraciones significativas. Sonda de alimentación con su extremo distal avanzado hasta duodeno.